Informe de TC de tórax

Descripción de hallazgos:
Árbol traqueo bronquial principal permeable. No se observan focos de condensación. En el segmento basal posterior del lóbulo inferior izquierdo se observa un nódulo de 5 mm (imagen 191). Nódulo de 5 mm en el segmento posterior del lóbulo superior derecho (imagen 98). Otros pequeños nódulos menores de 4 mm en los lóbulos superiores. Superficie pleural sin alteraciones. Corazón aumentado de tamaño, a expensas de las cámaras izquierdas. El VI mide hasta 53 mm de diámetro. Leve derrame pericárdico. Placas de ateroma calcificadas aórticas. Tronco de la arteria pulmonar de 41 mm de diámetro. Ductus arterioso permeable de 14 x 6 mm. No se observa linfonodos mediastínicos aumentados de tamaño. Esqueleto torácico sin lesiones traumáticas ni infiltrativas evidentes. Calcificaciones mamarias bilaterales. Nódulo hipodenso tiroideo derecho de 8 mm.

Impresión diagnóstica:
Pequeños nódulos pulmonares bilaterales de naturaleza indeterminada, sin cambios respecto a examen previo. Signos sugerentes de hipertensión pulmonar. DAP permeable. Cardiomegalia, con dilatación ventricular izquierda. Mínimo derrame pericárdico. Ateromatosis aórtica.